TC de tórax

Hallazgos:
Árbol traqueo-bronquial principal permeable. Ascenso del hemidiafragma izquierdo. No se observa focos de condensación. Atelectasias subsegmentarias en las bases pulmonares. No se observa nódulos sospechosos. Líquido laminar pleural derecho. Corazón de tamaño aumentado a expensas de aurícula izquierda. Válvula mitral protésica. En el mediastino anterior, por delante de la pared lateral del ventrículo derecho, se observa una imagen alargada con densidad de aproximadamente 40 UH, con espesor máximo de 11 mm , medido a nivel de la apófisis xifoides, que impresiona extenderse a través de un fino trayecto hacia superficial hasta el plano muscular, sin clara conexión con el plano cutáneo, esta imagen no presenta burbujas de gas ni paredes definidas. Dos soluciones de continuidad de las partes blandas de la pared torácica preesternal, la de ubicación craneal mide aproximadamente 9 cm de longitud y alcanza el plano muscular, asociada a aumento de densidad del tejido adiposo circundante y aisladas burbujas de gas, sin colecciones líquidas asociadas. Cambios post quirúrgicos de esternotomía, con alambres continuos. No se observa lesiones óseas destructivas, en particular, no hay ni imágenes de osteólisis esternal. Grandes vasos mediastínicos permeables, troncos supraaórticos elongados. No se observa linfonodos mediastínicos aumentados de tamaño. Pequeñas adenopatías en cadenas mamarias internas, la mayor a derecha de 7 mm. Nódulos hipodensos tiroideos sin cambios. Finos electrodos epicárdicos. Lesión hepática hipodensa de 18 mm de longitud en su eje mayor, posiblemente quística, sin cambios. Colelitiasis. Pequeña hernia de la línea media supraumbilical con contenido adiposo, sin signos de complicación.

Impresión diagnóstica:
Soluciones de continuidad en las partes blandas de la pared torácica en relación al cierre de esternotomía, con extensión al plano muscular. Contenido líquido mediastínico anterior, posiblemente hemático en resolución, en contexto postquirúrgico, tomográficamente no sugerente de mediastinitis. Adenopatías torácicas internas, de aspecto reactivo. Válvula mitral protésica. Colelitiasis. Nódulos tiroideos.